TC de tórax
Hallazgos: Árbol traqueo bronquial principal permeable. Pulmones sin imágenes de condensación. Nódulo pulmonar sólido subpleural, de bordes regulares de 7mm en segmento posterior de lóbulo superior derecho (imagen 93) y nódulo pulmonar sólido de 3mm de ubicación subpleural en segmento de anterior de lóbulo superior derecho, ambos sin variaciones. No han aparecido otros nódulos. No se observa derrame pleural. Superficies pleurales y pericardio sin lesiones. Corazón de tamaño normal. Grandes vasos mediastínicos son de calibre normal. Placas ateromatosas no calcificadas en aorta descendente. Linfonodos mediastínicos de tamaño normal. No se observa lesiones óseas infiltrativas en esqueleto torácico.
Impresión: Nódulos pulmonares en lóbulo superior derecho de naturaleza indeterminada, sin cambios. Ateromatosis aórtica.